Tomografía computada de tórax
Hallazgos: Cánula de traqueostomía. Aumento de grosor difuso de las paredes de la tráquea, bronquios fuentes , bronquios lobares y algunos segmentarios. No presenta cambios significativos con respecto a tomografía previa de Noviembre 2012. En los cortes en espiración se observaÑ - colapso de más del 90% del lumen de la tráquea, distal a la cánula de traqueostomía, quedando un lumen efectivo de 5 x 1 mm. - colapso de un 100% del bronquio fuente izquierdo - colapso de un 60% del bronquio fuente derecho, quedando con un lumen de 0,5 mm. - colapso de un 60% del bronquio intermedio , quedando con un lumen de 7 x 1 mm. - colapso de un 100% del bronquio del lóbulo medio (en inspiración su lumen es de 1 mm). - colapso de aproximadamente un 10% del bronquio del lóbulo inferior derecho que mide 7 mm en inspiración y 6 mm en espiración. - El bronquio del lóbulo inferior izquierdo se observa completamente obliterado en los cortes en inspiración y espiración . Signos de atrapamiento aéreo comprometiendo globalmente el pulmón izquierdo. En el lado derecho, el atropamiento es mayor en el lóbulo medio y en menor grado en lóbulo superior e inferior. Cámaras cardíacas de tamaño dentro de rangos normales. Abundantes placas calificadas en las paredes aórticas.
Impresión: Policondritis recidivante con traqueobroncomalacia secundaria.